Antecedentes clínicos de masa mediastino anterior. Hallazgos. Conglomerado de adenopatías ubicado principalmente en el mediastino prevascular, que alcanza 11 cm de diámetro axial. Determinan efecto compresivo sobre venas innominadas, yugular derecha y tráquea. Algunas adenopatías presentan áreas hipodensas compatible con necrosis. Adenopatías cervicales bajas, y supraclaviculares bilaterales, de hasta 35 mm. No se observan oclusiones vasculares. Tráquea desplazada hacia la izquierda, leve estenosis por compresión extrínseca en tercio medio intratorácico. Bronquios de calibre normal, permeables. No se identifican lesiones nodulares pulmonares ni áreas de condensación. No hay evidencia derrame pleural. Corazón de tamaño normal. No se observa derrame pericárdico, Arteria pulmonar de calibre conservado, de 20 mm. Aorta de calibre y trayecto normales. No se identifican lesiones óseas. Las imágenes de abdomen superior no muestran alteraciones.

Impresión diagnóstica:
Conglomerado de adenopatías mediastínicas, supraclaviculares y cervicales bajas, sugerente de proceso linfoproliferativo.